Tomografía computada de tórax
Hallazgos: Derrame pleural bilateral de moderada cuantía. Foco de condensación en el lóbulo inferior izquierdo comprometiendo completamente los segmentos basales. En el lóbulo inferior derecho se observa también foco de condensación periférico en relación a los segmentos basales. El árbol tráqueo bronquial principal se observa permeable. Las estructuras vasculares mediastínicas no presentan alteraciones salvo algunas placas calcificadas en las paredes aórticas. No se observa linfonodos mediastínicos aumentados de tamaño. Cámaras cardíaca de tamaño dentro de rangos normales.
Impresión: Foco de condensación en los lóbulos inferiores. La condensación periferica del lóbulo inferior derecho posiblemente corresponde a atelectasia pasiva secundaria al derrame. La condensación global del lóbulo inferior izquierdo es mas posible que corresponda a una neumonia.